TC de tórax

Hallazgos:
No se observan defectos de llene en arteria pulmonar y sus ramas pulmonares. Árbol traqueo bronquial principal permeable. Parénquima pulmonar de estructura conservada, sin focos de condensación ni nódulos pulmonares menores a 3 mm. Banda atelectásica basal izquierda. Superficies pleurales sin alteraciones. Tronco de la arteria pulmonar mide 32 mm. Aorta ascendente mide 42 mm y descendente 25 mm. Corazón de tamaño normal. VD/VI mayor a 1, Dilatación del ventrículo y aurícula derechos, incurvacion aneurismatica del septo interauricular hacia la izquierda, imagen de foramen oval permeable con flujo de contraste de derecha a izquierda. Abundante reflujo de contraste a venas hepáticas. Pericardio sin alteraciones. No se observa linfonodos mediastínicos mayores a 10 mm.

Impresión:
Examen sin hallazgos actuales de tromboembolismo pulmonar. Dilatación de tronco arteria pulmonar y aorta ascendente. Signos de hipertensión pulmonar, crecimiento de cavidades derechas e insuficiencia tricuspidea.